Informe de TC de tórax

Hallazgos:
El examen muestra una densidad lineal plegada en el bronquio fuente derecho y bronquio intermediario, que no se moviliza en el control post maniobras de tos y en control posterior con 12 dias de diferencia. Obstrucción completa del bronquio del segmento anterior del lóbulo superior derecho asociado a condensación de este segmento, con componente atelectásico y broncograma mucoso, sin observarse una masa o nódulo. El resto del árbol traqueo bronquial bilateral se encuentra permeable. Pequeños nódulos calcificados de aspecto benigno en el lóbulo superior izquierdo y lóbulo inferior derecho. No hay evidencia de derrame pleural ni neumotórax. Grandes vasos mediastínicos de calibre normal. Placa no calcificada en arteria subclavia izquierda, con estenosis de aproximadamente un 50%. No se observan linfonodos mediastínicos mayores de 10 mm. No hay evidencia de derrame pericárdico. Esqueleto óseo evaluable sin alteraciones.

Impresión:
Imagen sugerente de cuerpo extraño lineal o laminar en bronquio fuente derecho. Obstrucción central del segmento anterior del lóbulo superior derecho con condensación atelectásica del segmento anterior del lóbulo superior derecho.